TC de tórax

Hallazgos:
Árbol tráqueo-bronquial principal permeable. Grandes vasos mediastínicos de trayecto y calibre normal. Calcificaciones parietales en aorta, coronarias y subclavia izquierda. Atelectasia de lóbulo medio asociado a bronquiectasias por tracción. Nódulos en segmento anterior de LSD y en segmento superior de LII, sin cambios. Leve derrame pleural izquierdo, de mayor cuantia que en estudio previo, sin realce de las hojas pleurales. No se observa linfonodos mediastínicos aumentados de tamaño. Corazón de tamaño normal. Nódulo tiroideo izquierdo. Cambios postquirúrgicos en esófago distal.

Impresión:
Nódulos pulmonares de naturaleza indeterminada sin cambios respecto a control previo. Leve derrame pleural izquierdo.